Hallazgos:
Esófago torácico de características tomográficas normales. Corazón de tamaño normal. Arteria pulmonar de calibre conservado. La aorta torácica tiene un diámetro de 30 mm segmento ascendente y 19 mm segmento descendente, presenta placas parcialmente calcificadas en el arco, y especialmente en segmento descendente torácico, donde en tercio distal hay una imagen de úlcera penetrante en la pared lateral derecha de aproximadamente 5 mm de profundidad, sin evidencia de hematoma mural asociado, la aorta descendente distal es tortuosa. Troncos supraaórticos de origen convencional, permeables en segmentos visibles. Tráquea y ambos bronquios principales permeables. Pulmones parcialmente insuflados, no observo foco de consolidación, ni nódulos sospechosos. Superficies pleurales, pericardio sin alteraciones. No se demostró lesiones óseas destructivas.

Impresión:
Ateromatosis de la aorta torácica, con una imagen de úlcera penetrante en el segmento distal.